Descripción de hallazgos: Árbol traqueo-bronquial principal permeable. No se identifica imágenes de condensación. Nódulo sólido de 3 mm en el segmento basal posterior del lóbulo inferior derecho, sin cambios respecto a estudio previo. No han aparecido otros nódulos pulmonares. Superficies pleurales y pericardio sin alteraciones. Grandes vasos mediastínicos de calibre y trayecto conservados. Corazón de tamaño normal. No se identifican observan linfonodos mediastínicos ni axilares aumentado de tamaño. No se observa lesiones óseas infiltrativas ni destructivas en el esqueleto torácico. Tiroides aumentada tamaño, con nódulos bilaterales hipodensos de hasta 10 mm, sin variación significativa. Pequeña hernia hiatal por deslizamiento. Reservorio de quimioterapia en región pectoral derecha con extremo distal en vena cava superior.
Impresión diagnóstica: Nódulo pulmonar derecho, sin cambios. Bocio multinodular.